Descripción de hallazgos: Se observa casi completa desaparición del nódulo de 5 mm. del segmento anterior del lóbulo superior derecho , del nódulo de 5 mm. en el segmento superior del lóbulo inferior derecho y del nódulo con atenuación en vidrio esmerilado del segmento basal posterior del lóbulo inferior derecho. Desaparición del nódulo de 4 mm. del segmento superior del lóbulo inferior izquierdo. El otro nódulo de 3 mm. en el segmento anterior del lóbulo superior derecho permanece sin cambios. Nódulo calcificado de 5 mm. de diámetro en el segmento ápico posterior del lóbulo superior izquierdo, sin cambios. No se observa linfonodos mediastínicos aumentados de tamaño. Corazón discretamente aumentado de tamaño sin cambios. Calcificaciones en arterias coronarias.
Impresión diagnóstica: Se aprecia casi completa desaparición de la mayoría de los nódulos previamente descritos y estabilidad de uno de ellos .